DESCRIPCIÓN DE HALLAZGOS: Artefacto por movimiento respiratorio y cardiaco. Tráquea y bronquios principales permeables. Han aparecido aéreas multifocales parchadas de consolidación y vidrio esmerilado en los lóbulos superiores peribroncovasculares. Ha aumentado el derrame pleural bilateral conocido, siendo de leve a moderada cuantía. Se mantienen las atelectasias de los segmentos posteriores de ambos campos pulmonares. Corazón de tamaño normal. No se observa derrame pericárdico. Grandes vasos mediastínicos de calibre y trayecto conservado. Placas ateromatosas aórticas en el cayado aórtico y en la aorta torácica descendente. No se observa linfonodos mediastínicos ni hiliares aumentados de tamaño. Esqueleto torácico sin lesiones de aspecto traumático ni infiltrativas evidentes. Hernia hiatal por deslizamiento, sin cambios. Catéter de derivación cursando por el tejido subcutáneo de la pared torácica derecha, sin cambios de posición. Clips metálicos en el espesor del tejido mamario derecho.
IMPRESIÓN: Aparición de consolidaciones y vidrio esmerilado en los lóbulos superiores. Derrame pleural bilateral de discreta mayor cuantía. Ateromatosis aórtica. Hernia hiatal.